TC de tórax
Hallazgos: Árbol traqueobronquial principal permeable. Bronquiectasia cilíndrica basal posterior derecha aislada. Han aparecido múltiples nódulos pulmonares sólidos de distribución aleatoria (al menos 50), gran parte de ellos cavitados y otros con tenue halo en vidrio esmerilado. A modo ejemplo, los de mayor tamaño se ubican en segmento basal anterior del lóbulo inferior derecho de 21 mm (imagen 147), segmento anteromedial del lóbulo inferior izquierdo de 16 mm (imagen 181) y en el segmento apicoposterior de lóbulo superior izquierdo de 13 mm (imagen 81). No se identifican focos de condensación. Superficies pleurales sin alteraciones. Corazón de tamaño normal. Pericardio fino. Cambios postquirúrgicos de revascularización miocárdica. Adelgazamiento del miocardio septoapical con área hipodensa y dilatación sacular del ápex. Calcificaciones coronarias. Grandes vasos mediastínicos de calibre y trayecto normal. Arteria vertebral izquierda se origina directamente desde la aorta como variante. Ateromatosis aórtica y de troncos supraaórticos. Reservorio de quimioterapia prepectoral derecho con extremo distal del catéter en vena cava superior. Ha aparecido nódulo redondeado en el mediastino anterior, prevascular, de 14 mm. No se observan adenopatías mediastínicas o hiliares. Pequeño nódulo tiroideo derecho hipodenso de 6 mm. Alambres de esternotomía continuos. Esqueleto visible sin lesiones de aspecto agresivo.
Impresión: Múltiples nódulos pulmonares bilaterales, algunos cavitados, compatibles con metástasis. Nódulo prevascular de aspecto secundario. Adelgazamiento del miocardio septoapical con dilatación sacular del ápex, sugerente de secuela de infarto. Ateromatosis aortocoronaria y supraaórtica. Pequeño nódulo tiroideo derecho.